TC de tórax
Descripción de hallazgos: Árbol traqueo bronquial principal permeable. No se identifican focos de condensación. Nódulo sólido de 4 mm en el segmento posterior del LID, de menor tamaño que en examen previo (medía 5 mm). Pleura y pericardio sin alteraciones. Corazón de tamaño normal. Calcificaciones coronarias y en planos valvulares aórtico y mitral. El tronco de la arteria pulmonar mide 23 mm, la raíz de la aorta ascendente mide 43mm. Como variantes anatómicas se identifican arteria subclavia derecha aberrante y origen de la arteria vertebral izquierda directamente del cayado aórtico. Presencia de placas ateromatosas a nivel del cayado aórtico, algunas de ellas calcificadas. No se observa linfonodos mediastínicos mayores de 10 mm. No se identifican lesiones óseas traumáticas ni destructivas en este estudio. Reservorio subcutáneo pectoral izquierdo con catéter con extremo distal en tejidos blandos supraesternales. Pequeño nódulo hipodenso tiroideo derecho.
Impresión diagnóstica: Nódulo pulmonar basal derecho, de leve menor tamaño que en examen previo. Dilatación de la aorta ascendente. Posición anómala de catéter. Ateromatosis aortocoronaria.